TC DE TÓRAX
HALLAZGOS: Vía aérea principal permeable. Enfisema centroacinar moderado y paraseptal sustancial, con bulas de hasta 34 mm. Masa sólido-quística multiloculada en el LSD de 12 x 8 x 9 cm en los ejes transverso, anteroposterior y cefalocaudal, respectivamente. Hacia cefálico invade la pleura parietal y el tejido adiposo extrapleural adyacente. Hacia medial se extiende al mediastino superior y medio y sobrepasa la línea media, contactando tráquea distal y el bronquio fuente derecho, sin un plano de clivaje adiposo con estas estructuras, además, impronta la vena cava superior y comprime el cayado de la vena ácigos, que presenta lumen filiforme; además invade las estructuras broncovasculares para el lóbulo superior. Nódulo sólido de 4 mm en el segmento anterior del LSD (imagen 128) Nódulo sólido de 7 mm en el segmento basal posterior del LII (imagen 180). Pequeños nódulos calcificados bilaterales de 3 mm, benignos. No se observa derrame pleural ni pericárdico, sin embargo, hay estrecha relación entre parte de la masa necrótica del mediastino con el receso pericárdico superior, el que presenta leve realce. Corazón de tamaño normal. Ateromatosis de vasos coronarios. Grandes vasos mediastínicos permeables. El tronco de la arteria pulmonar mide 24 mm. Ateromatosis aórtica y de vasos supraaórticos. Adenopatías hiliares derechas, subcarinal, prevascular izquierda y paraaórticas con centro hipodenso de hasta 18 mm. No se identifican lesiones óseas traumáticas ni destructivas, Nódulos tiroideos en el lóbulo derecho de hasta 6 mm. Quistes hepáticos de aspecto simple, el mayor en el segmento IVb de 8 mm. Pequeño granuloma calcificado en el lóbulo derecho. Esplenomegalia leve.
IMPRESIÓN: Gran masa pulmonar de aspecto neoplásico en el lóbulo superior derecho, con invasión de la pleura visceral, tejido adiposo extrapleural y mediastino, según lo descrito. Adenopatías hiliares derechas y mediastínicas bilaterales. Nódulos sólidos bilaterales, indeterminados. Enfisema pulmonar moderado. Ateromatosis aortocoronaria y de vasos supraaórticos.